Informe de TC de tórax

Hallazgos:
Tronco de la arteria pulmonar de 25 mm de diámetro. Cámaras cardiacas de tamaño conservado, con relación VD/VI < 1. No se observa derrame pericárdico. Resto de grandes vasos mediastínicos sin alteraciones. Ateromatosis mixta del arco y aorta descendente. No se observan linfonodos mediastínicos aumentados de tamaño. Árbol traqueo-bronquial principal permeable. Moderado derrame pleural bilateral, con atelectasias parciales de ambos lóbulos inferiores. Engrosamiento del instersticio axial y periférico difuso, asociado a opacidades nodulares centrolobulillares mal definidas periféricas y áreas parcheadas en vidrio esmerilado, de predominio en LID. No se observa nódulos pulmonares sospechosos. Esqueleto torácico sin lesiones.

Impresión:
Examen sin evidencias de tromboembolismo pulmonar. Signos de edema pulmonar. Moderado derrame pleural bilateral. Leve ateromatosis aórtica.